Informe de TC de tórax
Hallazgos: Cánula de traqueostomía bien posicionada. Bronquios principales permeables. En el parénquima pulmonar persiste un compromiso difuso caracterizado por densidades reticulares de distribución periférica, con bronquioloectasias por tracción, sin evidencias de panalización. Respecto a examen previo persiste un foco de condensación con broncograma aéreo que compromete el lóbulo inferior izquierdo. Colección del plano pleural derecho bien delimitada, con drenaje tipo pigtail en su interior, que ha disminuido discretamente de tamaño respecto a estudio previo, muestra una comunicación con el estómago ascendido a nivel de la unión cérvico-torácica. Aorta y arteria pulmonar permeables. No observo colecciones mediastínicas. No observo neumotóráx. Extensa colección de la pared torácica izquierda, a nivel del plano músculo-aponeurótico, que mide 8,9 x 3 x 17 cm, con realce parietal.
Impresión: Extensa colección de la pared torácica izquierda. Colección del plano pleural derecho, fistulizada hacia estómago ascendido. Signos de enfermedad pulmonar difusa con elementos de fibrosis, condensación del lóbulo inferior izquierdo.